Tomografía computada de tórax
Descripción de hallazgos: Árbol traqueo-bronquial principal permeable. Lesión con densidad de partes blandas que rodea a los bronquios para los segmentos superior y basal posterior del LID, de mayor grosor que en el estudio previo. P.ej. el del segmento superior presentaba un grosor de hasta 9 mm y actualmente de 11 mm, y el posterior tenía un grosor de hasta 11 mm y actualmente de 13 mm. También han aumentado de tamaño los nódulos pulmonares periféricos del segmento posterior, el mayor de ellos medía 6 mm y actualmente mide 8 mm. El nódulo del segmento superior de 21 mm actualmente mide 23 mm. Los otros nódulos pulmonares visibles previamente presentan cambios no mayores de 1 mm. No se observan nuevos nódulos. No se observan imágenes de condensación. No se observa derrame pleural ni neumotórax. Corazón de tamaño normal. Grandes vasos mediastínicos de trayecto y calibre normales. Ateromatosis aortica parietal y coronaria. No se observan linfonodos mediastínicos aumentados de tamaño. Esqueleto torácico sin lesiones traumáticas ni infiltrativas evidentes. Catéter venoso central yugular derecho con extremo distal en VCS, sin cambios de posición.
Impresión: Aumento leve de tamaño de las lesiones de partes blandas peribronquiales y nódulos del segmento superior y posterior del lóbulo inferior derecho.